TOMOGRAFÍA COMPUTADA DE TÓRAX
DESCRIPCIÓN DE HALLAZGOS: Examen técnicamente adecuado, con buena opacificación de la arteria pulmonar y sus ramas. Se observan defectos de llene centrales en las arterias del segmento anterior del lóbulo superior derecho y del segmento superior del lóbulo inferior derecho compatibles con trombos. Existe otro dudoso defecto de llene central de la arteria para el segmento basal posterior del LID. Tronco de la arteria pulmonar de 28 mm de diámetro. Cámaras cardiacas de tamaño conservado, con relación VD/VI < 1. Pericardio sin alteraciones. Grandes vasos mediastínicos sin alteraciones. Mínima ateromatosis aórtica. No se observan linfonodos mediastínicos aumentados de tamaño. No se observa derrame pleural. Árbol traqueo-bronquial principal permeable. Atelectasias bibasales subsegmentarias. No se identifica imágenes de condensación ni nódulos mayores de 6 mm. Esqueleto torácico sin lesiones traumáticas ni infiltrativas evidentes.
IMPRESIÓN: Hallazgos compatibles con tromboembolismo pulmonar segmentario derecho de aspecto reciente, sin signos de sobrecarga ventricular derecha. Mínima ateromatosis aórtica.